Tomografía computada de tórax

Hallazgos:
Árbol traqueo bronquial principal permeable. Leve engrosamiento difuso de la pared de bronquios principales lobares y segmentarios. Focos nodulares de vidrio esmerilado de localización principalmente en lóbulos superiores. No se observan focos de condensación. Nódulo de 3mm en el segmento ápico posterior del LSI, de aspecto indeterminado. Nódulo calcificado en el segmento anterior del LSD de aspecto benigno. Fino retículo subpleural en el aspecto posterior de ambos pulmones sugerente de fenómenos hipoventilatorios. Grandes vasos mediastínicos de trayecto y calibre normales. Ateromatosis aórtica parcialmente calcificada. Cavidades cardiacas de tamaño normal. No se observa derrame pericárdico. No se identifican linfonodos mediastínicos aumentados de tamaño. Dos nódulos tiroideos derechos de 12 y 13mm de diámetro.

Impresión diagnóstica:
Focos nodulares en vidrio esmerilado de predominio apical que pueden corresponder a proceso inflamatorio infeccioso. Pequeño nódulo de aspecto indeterminado en el segmento ápico posterior del lóbulo superior izquierdo.